INFORME DE TC DE TÓRAX
DESCRIPCIÓN DE HALLAZGOS: Tubo endotraqueal con su extremo distal a 1.5 cm de la carina. Derrame pleural laminar a izquierda. Bandas atelectásicas en los segmentos basales de ambos lóbulos inferiores. Placas calcificadas en las paredes aórticas. No se observa linfonodos mediastínicos aumentados de tamaño. Tronco de la arteria pulmonar de calibre dentro de rangos normales. Calcificaciones en los velos aórticos. Calcificaciones en arterias coronarias. Cámaras cardíacas de tamaño normal. No se observa derrame pericárdico. Várices esofágicas. Nódulo tiroideo izquierdo de 1.5 cm.